Antecedentes clínicos:
Sepsis de foco pulmonar.

Descripción de hallazgos:
Examen limitado por artefacto de movimiento respiratorio y adquisición en espiración. Vía aérea principal permeable. Foco de condensación que compromete los segmentos basales posterior y lateral del lóbulo inferior derecho. Leve derrame pleural bilateral, algo mayor a izquierda. No se identifica nódulos de carácter sospechoso. Grandes vasos mediastínicos de calibre conservado. Calcificaciones parietales aórticas y el origen de los troncos supraaórticos. Corazón de tamaño conservado. Calcificaciones coronarias. No se observa linfonodos mayores de 10 mm. Hernia hiatal por deslizamiento. Secuela de fractura del cuerpo del esternón, no se observa lesiones óseas infiltrativas.

Impresión:
Foco condensación basal derecho. Leve derrame pleural bilateral. Ateromatosis aortocoronaria. Hernia hiatal.